Informe de TC de tórax

Hallazgos:
Árbol traqueobronquial principal permeable. Ha aumentado significativamente el compromiso pulmonar que se observa en el estudio previo. Actualmente se visualicen extensas áreas de aumento atenuación en vidrio esmerilado peribronquiales y periféricas que predominan en la regiones medias y superiores, en algunas zonas con distribución también centrolobulillar. En las regiones peribronquial centrales derechas se identifican imágenes de relleno alveolar.

Impresión diagnóstica:
No se observan nódulos mayores de es 4 mm. Atelectasia subsegmentaria basal izquierda. Superficies pleurales normales, sin engrosamientos o nódulos. Corazón de tamaño normal. Aorta torácica trayecto y calibre conservado. Arteria pulmonar de 31 mm de diámetro. Adenopatía hiliares bilaterales, paratraqueales superiores, subcarinales y paraaórticas de hasta 19 mm, de contornos bien delimitados, homogénea, sin calcificaciones. Las adenopatías hiliares son simétricas. Esqueleto torácico sin lesiones óseas traumáticas ni destructivas. Linfonodos abdominales levemente aumentados de tamaño. Impresión; Adenopatías hiliares y mediastínicas bilaterales, asociado a extenso compromiso parenquimatoso bilateral de predominio en vidrio esmerilado y micronodular que plantea el diagnóstico de una sarcoidosis. Una enfermedad linfoproliferativa o una silicosis parecen menos probables.